Informe de TC de tórax
Hallazgos: Tubo de traqueotomía bien posicionado. Tráquea y bronquios principales permeables. Pulmones levemente hipoinsuflados. No se observan focos de condensación pulmonar. Resolución de las opacidades nodulares y en vidrio esmerilado del segmento superior del lóbulo inferior derecho, persistiendo escasas en segmento basal posterior. Persisten las atelectasias bibasales. En este estudio no dirigido se observa un dudoso defecto de llene en una rama subsegmentaria de la arteria pulmonar para el segmento basal posterior del lóbulo inferior izquierdo. Superficie pleural y pericárdica sin alteraciones. No han aparecido adenopatías mediastínicos ni hiliares. Sonda enteral y catéter venoso central subclavio izquierdo, sin cambios. Resto sin cambios significativos.
Impresión: Resolución de las opacidades en vidrio esmerilado de aspecto inflamatorio-infeccioso presentes en estudio previo. Dudoso defecto de llene en una rama subsegmentaria basal izquierda, hallazgo que pudiera ser por fenómenos de flujo o de origen embólico.